TC de tórax
ANTECEDENTES CLINICOS: Laringectomía parcial. Tromboembolismo pulmonar. Se logra adecuada opacificación de la arteria pulmonar, la cual es de calibre normal a nivel de su tronco principal. No se observan defectos de llene endoluminales sugerentes de tromboembolismo pulmonar. En el lobulo inferior derecho se observa imagen sugerente de trombo en la vena pulmonar inferior. Engrosamiento intersticial peribroncovascular y periferico en este lobulo. Vasos mediastínicos de configuración habitual. Árbol traqueo bronquial permeable. Pulmones moderadamente insuflados, con signos de hipoventilación en ambas bases y condensaciones probablemente atelectásicas. Derrame pleural bilateral. Se observa además algunas opacidades nodulares periféricas en ambos campos pulmonares, más evidentes a derecha. Neumomediastino de gran cuantía que se extiende a pared toracica y cuello. No hay evidencias de neumotórax. No se observan linfonodos mediastínicos aumentados de tamaño.
Impresión: Examen negativo para tromboembolismo pulmonar. Imagen sugerente de trombo en vena pulmonar inferior derecha. Signos de edema en el lobulo inferior derecho. Derrame pleural bilateral, asociado a condensación probablemente atelectásica bibasal. Pequeñas opacidades periperiféricas pulmonares, de aspecto inespecífico. Neumomediastino.